Informe de TC de tórax
Descripción de hallazgos: Catéter de quimioterapia subclavio izquierdo con su extremo distal en vena cava superior. Árbol traqueo bronquial principal de calibre conservado y permeable. Nódulo pulmonar de 9 mm en el segmento apical del lóbulo superior derecho. Nódulo de 2 mm en el segmento apical del lóbulo superior derecho. Nódulo de 22 mm en el lobulo superior izquierdo, en el limite entre el segmento lingular superior y el apicoposterior , contactando la cisura mayor. . No se identifica derrame pleural ni neumotórax. Aorta torácica, arteria pulmonar y tronco arteriales supra aórticos de calibre conservado. Pequeñas calcificaciones parietales aórticas. Corazón de tamaño normal sin derrame pericárdico. Adenopatía pre traqueal de 10 mm.
Impresión: Nódulos pulmonares bilaterales con aspecto de implantes secundarios. Ateromatosis cálcica aórtica.